Tomografía computada de tórax
Hallazgos: Aorta ascendente muestra un calibre de 32 mm. Endoprótesis aórtica que se extiende desde el cayado aórtico hasta el nivel del ostium de la vena pulmonar inferior izquierda, permeable, sin evidencias de fugas. El origen del tronco arterial braquiocefálico se encuentra permeable. El origen de la subclavia y carótida izquierda están ocluidos. La arteria subclavia izquierda impresiona contrastarse desde la arteria vertebral ipsilateral. A nivel del arco aórtico, fuera del margen de la prótesis, se observa aneurisma completamente trombosado que mide 7.7 cm de diámetro mayor, sin variación al comparar con examen pre-operatorio. Aorta torácica tortuosa y con placas de ateromas, algunas de ellas irregulares, parcialmente calcificadas, presenta una disminución de calibre por acodadura en su tercio distal de aproximadamente 10 mm con una dilatación postestenotica que alcanza los 30 mm. Tronco celíaco, arterias mesentéricas superior e inferior y arterias renales permeables a nivel de su origen. Corazón de tamaño conservado. No se observa linfonodos mayores de 10 mm en el mediastino. Vía aérea central permeable. Opacidad en vidrio esmerilado en segmento posterior del lóbulo superior derecho, inespecífica. No se observa derrame pleural ni neumotórax. Nódulo pulmonar subpleural derecho de 3 mm, sin variaciones, probablemente corresponda a linfonodo intrapulmonar. Imagen hipodensa hepática de aspecto quístico de 15 mm e imagen quística de la cola del páncreas de aproximadamente 10 mm. Nódulo suprarrenal izquierdo de 13 mm.
Impresión: Control endoprótesis de aorta torácica sin evidencias de complicación. Oclusión del origen de las arterias carótida y subclavia izquierda. Aterosclerosis aórtica. Área de estenosis relativa a nivel de aorta torácica distal por acodadura. Imagen quística hepática y quiste de la cola del páncreas sin variaciones significativas de tamaño. Nódulo suprarrenal izquierdo de naturaleza indeterminada.